TC de tórax

Hallazgos:
Vía aérea principal permeable. No se observa condensaciones. Engrosamientos pleuroparenquimatosos apicales bilaterales. Leve enfisema pulmonar centrolobulillar. Nódulo ovalado en relación a la cisura menor, con respecto a linfonodo intrapulmonar. Pequeño nódulo sólido de 3 mm en el segmento medial del lóbulo medio (imagen 184), otro nódulo sólido también de 3 mm en el segmento basal posterior del lóbulo inferior derecho (298) y nódulo adyacente a vaso sólido de 6 mm en el mismo segmento (249). Nódulos de 3 mm en los segmentos basal anteromedial y basal lateral del lóbulo inferior izquierdo (228 y 245). No se observa derrame pleural. Grandes vasos mediastínicos de calibre conservado. Mínimas calcificaciones parietales en el arco aórtico. Corazón de tamaño normal, no se observa derrame pericárdico. No se observa adenopatías. Sin lesiones óseas de carácter agresivo.

Impresión diagnóstica:
Pequeños nódulos pulmonares bilaterales de naturaleza indeterminada. Enfisema pulmonar.